Informe de TC de tórax

Hallazgos:
Árbol traqueo bronquial principal permeable. En el parénquima pulmonar persiste dos nódulos no calcificados en el campo derecho, ambos de 3 mm de diámetro, el primero ubicado en el segmento medial del lóbulo medio y el segundo en el segmento lateral de este mismo lóbulo. No impresionan haber variado significativamente respecto a controles previos. En el campo pulmonar izquierdo destaca una masa periférica, de aspecto pleural, que se ubica adyacente al segmento anterior del lóbulo superior izquierdo, mide 6 x 1.8 cm, y no presenta variaciones significativas respecto a control previo. Hay derrame pleural izquierdo de moderada cuantía e imágenes nodulares que impresionan corresponder a nódulos pleurales de la superficie diafragmática, alcanzan un tamaño de 3.5 x 2 cm y no han presentado variaciones significativas respecto a control previo, el derrame que se comenta ha aumentado discretamente respecto al control previo. En el lóbulo superior derecho persisten imágenes compatibles con secuelas de neumonitis actínica. En el mediastino no observo adenopatías. La aorta y la arteria pulmonar son de calibre normal. Corazón de tamaño normal, no observo derrame pericárdico. Hay algunos linfonodos no mayores a 10 mm en el área paracardíaca izquierda. No observo lesiones óseas.

Impresión:
Control de Ca de mama con compromiso pleural izquierdo, las masas nodulares a nivel pleural izquierdo han permanecido estables, ha aumentado el derrame pleural. Pequeños nódulos pulmonares a derecha, sin variaciones significativas. Secuelas de neumonitis actínica en lóbulo superior derecho.